INFORME DE TC DE TÓRAX

Antecedentes clínicos disnea en estudio. Observación de enfermedad pulmonar intersticial difusa. Hallazgos. Tráquea y bronquios de calibre normal, permeables. Escasas secreciones traqueales. Opacidad focal en vidrio esmerilado de 27mm unción pequeño foco de condensación anterior de 4 mm. Pequeño granuloma calcificado residual de 2mm en lóbulo inferior derecho. No se identifican otras lesiones nodulares pulmonares ni áreas de condensación. No hay evidencia de enfermedad pulmonar intersticial difusa. No se observa derrame pleural. Corazón de tamaño normal. Arteria pulmonar de calibre conservado. Calcificación severa de arterias coronarias. Calcificación leve valvular aórtica. Aorta de calibre normal, con placas de ateroma calcificadas al igual que en troncos vasculares supraaórticos. Origen común de arteria carotídea común izquierda desde tronco braquiocefálico. No se identifican adenopatías en el mediastino. No se observan lesiones óseas destructivas. Cambios degenerativos de la columna dorsal.

IMPRESIÓN:
Opacidad pulmonar focal en lóbulo medio, aspecto inflamatorio, se sugiere controlar. Calcificación coronaria severa.